HALLAZGOS:
Tráquea y bronquios principales permeables. No se identifican imágenes de condensación. Tronco arterial pulmonar de 26 mm. Pequeños defectos de llene lineal y periféricos en rama de la arteria pulmonar para el lóbulo inferior izquierdo, con extensión filiforme hacia los segmentos anteromedial y lateral, así como también otro en el segmento basal posterior de lóbulo inferior derecho, que pueden corresponder a restos de trombos antiguos. Corazón de tamaño normal. No se identifican signos de sobrecarga ventricular derecha. Nódulo sólido paracisural de 7 mm en el segmento posterior de lóbulo superior derecho. Existen otros pequeños nódulos sólidos bilaterales, todos menores de 4 mm, A modo de ejemplo, se localizan en el lóbulo superior derecho (imágenes 78 y 120), segmento apicoposterior del lóbulo superior izquierdo (imagen 106), língula (imágenes 135, 145 y 154), lóbulo inferior derecho (imágenes 152, 171 y 192) y en segmento lateral del lóbulo inferior izquierdo (imagen 219), Pequeños nódulos calcificados benignos bilaterales, el de mayor tamaño de 3 mm en el lóbulo inferior izquierdo. Pericardio sin alteraciones. No se observa derrame pleural. Grandes vasos mediastínicos de calibre y trayecto conservados. Calcificaciones en vasos coronarios. No se identifican linfonodos mediastínicos ni axilares aumentados de tamaño. Esqueleto torácico sin lesiones infiltrativas ni destructivas evidentes.

IMPRESIÓN DIAGNÓSTICA:
Nódulo pulmonar derecho de naturaleza indeterminada. Pequeños nódulos pulmonares bilaterales, inespecíficos. Hallazgos sugerentes de tromboembolismo pulmonar de aspecto antiguo, observando en control actual trombos lineales para el lóbulo inferior izquierdo y en algunas ramas segmentarias bilaterales. Ateromatosis coronaria.